TC DE TÓRAX

HALLAZGOS:
Vía aérea principal permeable. Persisten sin cambios significativos las pequeñas bronquiectasias quísticas y cilíndricas predominantes en lóbulos medio y superior derecho. No se identifican focos de condensación ni nódulos sospechosos. Estabilidad del compromiso parenquimatoso con similar cuantía de las áreas de retículo con respeto subpleural, asociadas a vidrio esmerilado y bronquiolectasias por tracción periféricas de los lóbulos inferiores. No han aparecido áreas de panal. No se observa derrame pleural ni neumotórax. Corazón de tamaño normal. Calcificación coronaria en DA sin cambios. Grandes vasos mediastínicos de trayecto y calibre conservado. Pequeñas placas ateromatosas calcificadas en aorta descendente. No se observa adenopatías mediastínicas. Esqueleto torácico sin lesiones óseas destructivas. Secuela de fractura del 8vo arco costal izquierdo sin cambios. Pequeño nódulo de mama derecha de 8 mm, sin cambios.

IMPRESIÓN:
Estabilidad de la enfermedad pulmonar difusa con algunos elementos de fibrosis, con patrón sugerente de NSIP. Bronquiectasias bilaterales, sin cambios. Ateromatosis aortocoronaria.